TC de tórax
Descripción de hallazgos: Vía aérea principal permeable. Escasas imágenes de enfisema. No se observan focos de condensación ni nódulos sospechosos. No se observa derrame ni engrosamientos pleurales. Corazón de tamaño normal. Leve cantidad líquido pericárdico. Aorta torácica y arteria pulmonar de calibre conservado. No se observan adenopatías mediastínicas o hiliares. Masa cervical inferior derecha, que reemplaza el lóbulo tiroideo derecho . Espondilosis dorsal. No hay lesiones óseas destructivas. Cálculo vesicular de 25 mm como hallazgo incidental.
Impresión diagnóstica: Leve enfisema. Masa cervical inferior derecha de origen tiroideo.